Informe de TC de tórax

Hallazgos:
Corazón y vasos mediastino de calibre y trayecto normal, moderada ateroma del arco aórtico y aorta descendente caracterizado por placas parcialmente calcificadas. No se demostró adenopatías en mediastino. Pleural y pericardio sin alteraciones. No se demostró lesiones óseas destructivas. Nódulos pulmonares inferiores a 4 mm que permanecen estables. Finas atelectasias subsegmentarias en lóbulo medio y língula y lóbulos inferiores, no evidentes en estudio previo.

Impresión:
Pequeños nódulos pulmonares indeterminados, estables. Ateroma de la aorta torácica. Finas atelectasias subsegmentarias.